Descripción de hallazgos: Se obtuvo buena opacificación del tronco y las ramas de la arteria pulmonar. Se identifica defecto de llene compatibles con trombos en ramas segmentaria anterior y apical del LSD, segmentaria medial del LMD y lobar inferior izquierda. Calibre del tronco de la arteria pulmonar alcanza 2,3 cm. La relación entre el diámetro del ventrículo derecho y el ventrículo izquierdo es menor a 1. Persiste condensación en segmento posterior del LID, de menor tamaño con respecto a estudio previo. Leve derrame pleural a derecha. Árbol tráqueo-bronquial principal permeable. No se observa linfonodos mediastínicos aumentados de tamaño. Corazón de tamaño normal.
Impresión: Tromboembolismo pulmonar bilateral. Condensación basal derecha Leve derrame pleural derecho.